TC de tórax
Hallazgos: Tráquea y bronquios principales permeables. El nódulo que fue descrito en lóbulo medio ya no es visible, se encuentra incluído en un área de consolidación periférica y retracción del parénquima, correspondiente a fibrosis actínica cortical del lóbulo medio, la cual también compromete parte del lóbulo superior derecho. Aumento de volumen, engrosamiento cutáneo y edema de la mama derecha en este mismo contexto. No se observa derrame pleural ni neumotórax. Nódulo calcificado de 5 mm. en la periferia del lóbulo medio, benigno. No se observa otros nódulos pulmonares, ni signos de linfangitis. En el mediastino no se demuestra adenopatías. Corazón y vasos de calibre y trayecto normales. En ventana ósea no se demuestra lesiones destructivas.
Impresión: Cambios propios de fibrosis actínica cortical del lóbulo medio Resolución de nódulo previamente descrito. No observo evidencia de diseminación torácica.